TC de tórax

Hallazgos:
Examen técnicamente adecuado, con buena opacificación de la arteria pulmonar y sus ramas. Reservorio de quimioterapia en región pectoral derecha, con extremo distal en vena cava superior. No se observan defectos de llene en el árbol arterial pulmonar compatibles con trombos. Tronco de la arteria pulmonar de 19 mm de diámetro. Cámaras cardiacas de tamaño conservado, con relación VD/VI < 1. Grandes vasos mediastínicos sin alteraciones. No se observan linfonodos mediastínicos aumentados de tamaño. No se observa neumomediastino. Superficies pleurales y pericardio sin alteraciones. Árbol traqueo-bronquial principal permeable. Pulmones adecuadamente insuflados, con múltiples nódulos pulmonares sólidos, diseminados bilateralmente de hasta 10 mm, compatible con implantes secundarios. Esqueleto torácico sin lesiones. Tiroides aumentada de tamaño, con múltiples nódulos sólidoquísticos, el mayor de ellos a nivel del istmo de 20 mm y en el lóbulo derecho de 22 mm.

Impresión:
Examen sin evidencias de tromboembolismo pulmonar. Nódulos pulmonares sólidos compatible con implantes secundarios. Bocio multinodular. Evaluar dirigidamente.